Antecedentes:
Hiperplasia benigna de próstata. Obs tumor pulmonar. Se dispone examen previo del 24-2-15 para comparar.

Hallazgos:
Vía aérea principal permeable. No se observan imágenes de condensación ni nódulos pulmonares mayores 5 mm de diámetro. Corazón de tamaño normal. Pericardio fino. No se observa derrame pleural. Grandes vasos mediastínicos de trayecto y calibre normal. Tronco de la arteria pulmonar mide 24 mm de diámetro. No se observan linfonodos mediastínicos aumentado de tamaño. Las lesiones líticas, expansivas, bordes escleróticos y sin reacción perióstica evidentes, ubicadas en la en el arco posterior de la cuarta y séptima costilla izquierda y en los cuerpo vertebral de T1 y T7, presenta aumento de tamaño respecto estudio con mantención de su componente de tejido adiposo. La lesión lítica, expansiva, de bordes escleróticos, del arco anterior de la séptima costilla izquierda presenta un aumento de tamaño y adelgazamiento de su cortical en sus segmentos anteriores y mediales respecto al estudio previo, además no presenta componente graso evidente, por lo que no se puede descartar una transformación maligna de esta lesión No se observa nueva lesión en el esqueleto torácico.

Impresión:
La lesión lítica expansiva del arco costal anterior de la séptima costilla, presentado un aumento de su tamaño y adelgazamientos de sus corticales asociado a ausencia componente graso, lo que podría indicar una transformación maligna. El resto de las lesiones líticas descritas presentan un aumento de tamaño respecto a estudio previo, se sugiere controlar. No se observan hallazgos sospechosos de un tumor pulmonar.